HALLAZGOS:
Tráquea y árbol bronquial principal permeable. Disminución del volumen del campo pulmonar derecho, con ascenso del hemidiafragma y atelectasias subsegmentaria del lóbulo inferior derecho. No se identifican focos de condensación. Se mantienen sin cambios significativos los pequeños nódulos del pulmón izquierdo, todos menores de 3 mm (imágenes 120, 130, 188 y 190). no han aparecido nuevos nódulos pulmonares. No se observa derrame pleural ni pericárdico. Cambios postquirúrgicos de esofagectomía, con ascenso gástrico y de asas intestinales hacia el tórax. Corazón de tamaño normal. Grandes vasos mediastínicos de calibre y trayecto conservados. El tronco de la arteria pulmonar mide 22 mm. No se observan adenopatías axilares. Linfonodos mediastínicos menores de 10 mm. Esqueleto torácico sin lesiones de aspecto agresivo.

IMPRESIÓN DIAGNÓSTICA:
Nódulos pulmonares, estables. Cambios postquirúrgicos de esofagectomía ascenso gástrico y de asas intestinales. Ascenso del hemidiafragma derecho.